Informe de TC de tórax

Descripción de hallazgos:
Árbol tráqueo-bronquial principal permeable. Enfisema centrolobulillar y paraseptal bilateral, más acentuado en lóbulos superiores. Pulmones sin imágenes de condensación. Nódulo de 7 mm en el segmento anterior del LSD. No se observa derrame pleural. No se observa linfonodos mediastínicos aumentados de tamaño. Linfonodos calcificados en hilio izquierdo. Corazón de tamaño normal. Grandes vasos mediastínicos de trayecto y calibre normal. Calcificaciones aórticas.

Impresión diagnóstica:
Nódulo pulmonar derecho de naturaleza indetermianda. Moderado enfisema bilateral. Ateromatosis aórtica.